Hallazgos: Tráquea y bronquios permeables. Persiste foco de condensación en relación a los segmentos basales del lóbulo inferior derecho. Moderado derrame pleural derecho. No se observan signos de neumotórax. Grandes vasos mediastínicos son de calibre conservado, con presencia de algunas calcificaciones parietales aórticas. Adenopatía pre traqueal de 10 mm de diámetro menor, no identificándose otros linfonodos mediastínicos aumentados de tamaño. Corazón de tamaño normal. Pericardio sin alteraciones. En forma incidental se identifica un cálculo vesicular calcificado de 20 mm, sin signos inflamatorios circundantes. Sonda enteral con extremo distal en tercera porción del duodeno. Se identifican algunas bronquiectasias en el lóbulo superior derecho.
Impresión: Persiste condensación del lóbulo inferior derecho, asociada a derrame pleural ipsi lateral. Ateromatosis cálcica aórtica. Adenopatía pre traqueal, de aspecto inespecífico. Persisten bronquiectasias del lóbulo superior derecho.